Informe de TC de tórax

Descripción de hallazgos:
Árbol traqueo-bronquial principal permeable. Bronquiectasias aisladas en LM. Pulmones adecuadamente insuflados, sin imágenes de condensación. Nódulo poligonal en el segmento medial del LM, de 6 mm (imagen 55). Existe otro nódulo de similares características, de 4 mm en el segmento basal lateral derecho (imagen 81). Nódulo de 4 mm paracisural izquierdo (imagen 70). Superficies pleurales y pericardio sin alteraciones. Corazón de tamaño normal. Grandes vasos mediastínicos de trayecto y calibre normales. El tronco de la arteria pulmonar mide 24 mm. Ateromatosis coronaria. No se observan linfonodos mediastínicos aumentados de tamaño. Esqueleto torácico sin lesiones traumáticas ni infiltrativas evidentes. Pequeña hernia hiatal por deslizamiento. Incidentalmente, se observan dos imágenes redondeadas hipodensas en parénquima esplénico, que pueden corresponder a quistes.

Impresión:
Pequeños nódulos pulmonares bilaterales, de naturaleza indeterminada. Bronquiectasias aisladas en LM. Ateromatosis coronaria.